Hallazgos: Árbol traqueobronquial principal permeable, con engrosamiento difuso las paredes bronquiales. Extenso enfisema centrolobulillar y paraseptal, de predominio en lóbulos superiores, con algunas imágenes bulosas apicales derechas de hasta 3 cm. No se observa focos de condensación. Nódulo de 7 mm con retracción del parénquima adyacente en el segmento superior del LII (Im 173). Algunos nódulos pulmonares derechos menores de 6 mm. Atelectasias subsegmentarias basales. Como variante anatómica se observa lóbulo de la vena ácigos. Engrosamiento pleural retráctil apical bilateral, mayor a izquierda. No se observa derrame pleural. Corazón de tamaño normal. Ateromatosis coronaria y valvular aórtica. Placas ateromatosas en vasos supraaórticos. Ateromatosis aórtica difusa, asociada a una saliente de perfil sacular en la pared lateral derecha del cayado aórtico. Aneurisma de aorta abdominal infrarrenal de 49 x 57 mm con hipodensidad luminal sugerente de trombo intramural. Ganglios mediastínicos de tamaño normal. Esqueleto óseo visible, sin lesiones destructivas.
Impresión diagnóstica: Extenso enfisema pulmonar. Aneurisma de aorta abdominal infrarrenal y pequeño aneurisma sacular del arco aórtico. Ateromatosis coronaria y aórtica. Pequeños nódulos pulmonares bilaterales de naturaleza indeterminada.